Hallazgos:
Árbol traqueo-bronquial principal permeable. Pulmones sin imágenes de condensación ni nódulos de aspecto sospechoso. Bandas atelectásicas bibasales. Superficies pleurales y pericardio sin alteraciones. Corazón de tamaño normal. Grandes vasos mediastínicos de trayecto y calibre normales. No se observan linfonodos mediastínicos aumentados de tamaño. Fractura conminuta de clavícula derecha en el tercio medio.

Impresión:
Fractura conminuta de clavícula derecha a nivel del tercio medio.